Hallazgos:
Árbol trqueobronquial principal permeable. No se observa foco de condensación ni nódulos sospechosos. No se identifica derrame pleural. Corazón de tamaño normal, sin derrame pericárdico. Calcificación coronaria derecha. Grandes vasos mediastinicos de trayecto y calibre conservados. Fina calcificación parietal en el tronco arterial braquiocefálico derecho. No se observan linfonodos aumentados de tamaño. En el esqueleto torácico no se identifican lesiones óseas destructivas. Cálculo de 3 mm en el seno renal derecho, no obstructivo.

Impresión:
Ateromatosis coronaria. Nefrolitiasis derecha no obstructiva.